TC de tórax
Hallazgos: Tubo endotraqueal bien posicionado, bronquios principales permeables. Condensaciones con broncograma aéreo de los lóbulos inferiores, de mayor extensión que en estudio previo. Condensación del lóbulo medio, sin cambios. Ha aparecido leve engrosamiento septal liso bilateral. Disminución significativa del neumotórax izquierdo, neumotórax laminar a derecha. Escaso derrame pleural bilateral, sin cambios significativos. Corazón de tamaño normal. Ha disminuido el derrame pericárdico, actualmente de leve cuantía. Grandes vasos mediastínicos de trayecto y calibre normales. No se observa linfonodos mediastínicos aumentados de tamaño. Tubos de drenaje pleural bilateral y sonda enteral con extremo distal en cuerpo gástrico, sin cambios. Vía venosa yugular derecha, con extremo distal en vena cava superior. Fino catéter de drenaje en el receso pericárdico venoso pulmonar izquierdo. Inmovilización de la columna dorsal, con barras y tornillos de osteosíntesis, que generan artefacto metálico, lo que limita la evaluación de el estudio. Incidentalmente se identifica aumento de volumen difuso de la glándula tiroides, que se sugiere estudiar dirigidamente con ultrasonido.
Impresión: Condensaciones en los lóbulos inferiores, de mayor extensión que en estudio previo. Leve derrame pericárdico y leve derrame pleural bilateral. Neumotórax bilateral, mayor a izquierda, de significativa menor cuantía. Algunos signos de edema pulmonar.